TC DE TÓRAX

HALLAZGOS:
Árbol traqueo-bronquial principal permeable. Cambios postquirúrgicos de lobectomía superior derecha y segmentectomía de LID, con suturas a este nivel. Incontables nódulos sólidos en ambos campos pulmonares, algunos de ellos de base pleural, de hasta 17 mm. No se observan imágenes de condensación. Pericardio sin alteraciones. Derrame pleural laminar a izquierda. Corazón de tamaño normal. Stents de revascularización coronaria. Grandes vasos mediastínicos de trayecto y calibre normales. Placas de ateroma calcificadas en la aorta. Adenopatías subaórticas, paratraqueales, subcarinales, prevasculares e hiliares bilaterales de hasta 11 mm. Lesiones líticas en 5° y 6° arco costal izquierdo, 9º arco costal posterior derecho, ángulo inferior de la escápula izquierda y múltiples cuerpos vertebrales. Fractura de aspecto antiguo de 4° arco costal posterior derecho.

IMPRESIÓN DIAGNÓSTICA:
Numerosos nódulos pulmonares bilaterales, asociados a lesiones líticas según lo descrito, con aspecto de implantes secundarios de neoplasia conocida. Derrame pleural laminar a izquierda.